Descripción de hallazgos:
Pulmones hipoinsuflados. Bandas atelectásicas en ambos lóbulos inferiores. Nódulo de 3.6 mm. en el segmento anterior del lóbulo superior derecho. Nódulo de 3 mm. de diámetro en el lóbulo medio. No se observa derrame pleural. Silueta cardíaca de tamaño normal. Las estructuras vasculares mediastínicas no presentan alteraciones. No se observa linfonodos mediastínicos aumentados de tamaños.

Impresión:
Pequeños nódulos de naturaleza indeterminada.